Hallazgos: Árbol traqueo-bronquial principal permeable. Leve engrosamiento parietal bronquial difuso. Pulmones adecuadamente insuflados, sin imágenes de condensación. Estabilidad de los nódulos sólidos de 4 mm en el segmento apicoposterior del lóbulo superior izquierdo (imagen 74) y en el segmento basal lateral del lóbulo inferior izquierdo (imagen 213) desde 2010. No se observa nuevos nódulos. Tenue patrón de atenuación en mosaico pulmonar bilateral, de predominio superior, con áreas de atrapamiento aéreo en adquisición en espiración. Superficies pleurales y pericardio sin alteraciones. Corazón de tamaño normal. Calcificaciones del plano valvular aórtico. Grandes vasos mediastínicos de trayecto y calibre normales. Ateromatosis parcialmente calcificada aórtica y de vasos supraaórticos. No se observan linfonodos mediastínicos ni axilares aumentados de tamaño. Esqueleto torácico sin lesiones infiltrativas ni traumáticas evidentes. Reservorio de quimioterapia pectoral derecho con extremo del catéter en vena cava superior. Fragmento de catéter central izquierdo con extremo distal en vena cava superior. Nódulo tiroideo izquierdo de 16 mm, sin cambios significativos. Pequeña hernia hiatal por deslizamiento.
Impresión: Sin evidencia de diseminación torácica. Mosaico pulmonar bilateral y atrapamiento aéreo, pudieran traducir bronquiolitis constrictiva. Resto sin cambios significativos.